TC de tórax
Descripción de hallazgos: Tráquea de calibre y grosor conservado. Atelectasia completa del lóbulo superior derecho con retracción medial. Disminución de calibre del bronquio para el lóbulo superior derecho, sin una evidente masa a este nivel. Bronquio para el lóbulo medio de calibre normal. Disminución de calibre del bronquio para el segmento medial y lateral del lóbulo medio, especialmente este último. Leve dilatación bronquial post estenótica. El resto de los bronquios se observan de calibre normal y permeables. Leves signos de enfermedad pulmonar intersticial caracterizada por opacidades lineales de predominio cortical periférico. No se observan nódulos sospechosos con focos de condensación. No se observa derrame pleural. Grandes vasos de trayecto y calibre conservado. No se visualizan adenopatías hiliares o mediastínicas o masas hiliares derechas. Placas de calcio en la pared aórtica y arterias coronarias. Corazón aumentado de tamaño.
Impresión: Atelectasia completa del lóbulo superior derecho con estenosis del bronquio para este lóbulo. Estenosis segmentaria en bronquios para el lóbulo medio especialmente el segmento lateral. Signos de leve enfermedad pulmonar intersticial. Ateroesclerosis aórtica y coronaria. Cardiomegalia.